TC de tórax
Hallazgos: Tráquea y grandes bronquios permeables. Pulmones bien insuflados. Nódulo de 11 mm en lóbulo superior derecho (imagen 92), previamente medía 9 mm. Nódulo alargado de 7 mm en lóbulo superior derecho (imagen 153), que permanece estable. Nódulo de 11 mm en la língula (imagen 166), previamente de 8 mm. Nódulo de 4 mm en lóbulo superior derecho (imagen 99), estable. Un nódulo de 6 mm en lóbulo inferior derecho (imagen 224), que previamente medía 4 mm. No observo nódulos pulmonares nuevos. Adenopatía mediastínica paratraqueal derecha, con marcado realce tras la administración de contraste, que mide 12 mm de diámetro menor (versus 7 mm en estudio previo (imagen 107). Corazón y los grandes vasos del mediastino son de calibre y trayecto normales. Lobulación diafragmática izquierda de aspecto postquirúrgico. No se demostró derrame pleural ni pericárdico.
Impresión diagnóstica: Nódulos pulmonares, algunos permanecen estables y otros muestran crecimiento respecto a estudio precedente. Adenopatía mediastínica, de mayor tamaño que en estudio previo. Resto del estudio sin variación.